Tomografía computada de tórax

Descripción de hallazgos:
Árbol tráqueo-bronquial principal permeable, con algunas secreciones en su interior. No se observa focos de condensación. Las opacidades en vidrio esmerilado de los lóbulos superiores presentes en el año 2014, ya no están presentes. No se observa nódulos de aspecto sospechoso. Corazón de tamaño normal. No se observa derrame pericárdico. Grandes vasos mediastínicos de calibre y trayecto habituales. No se observa engrosamiento ni derrame pleural. No se observa linfonodos mediastínicos ni hiliares aumentados de tamaño. Catéter de quimioterapia pectoral derecho con su extremo distal en vena cava superior. Esqueleto torácico sin lesión ósea destructiva. Incidentalmente en abdomen se observa nefrolitiasis caliciar no obstructiva bilateral, lesión quística renal izquierda y hepática.

Impresión:
Control de linfoma, sin signos de recidiva intratorácica. Litiasis renal.